Antecedentes:
Lesión subpleural derecha, sospecha de cáncer submandibular.

Descripción de hallazgos:
Vía aérea principal permeable. Bandas parenquimatosas asociadas a bronquiectasias y retracción pleural en la región medial de los segmentos apical y posterior del lóbulo superior derecho, de aspecto cicatricial. No se observa focos de condensación. Leve enfisema centrolobulillar. Nódulos pulmonares sólidos bilaterales de distribución aleatoria, al menos 8, el mayor de 7 mm subpleural en el segmento basal anteromedial del lóbulo inferior izquierdo. No se observa derrame pleural. Nódulo bien delimitado de 12 mm en el tejido adiposo extrapleural posteroapical derecho, con centro adiposo, inespecífico, de aspecto no agresivo. Grandes vasos mediastínicos de calibre normal, con extensas placas de ateroma parcialmente calcificadas, varias hipodensas de superficie irregular, especialmente en el arco y en la aorta descendente. Corazón aumentado de tamaño, por dilatación de las cavidades izquierdas. Calcificaciones en arterias coronarias. Leve cantidad líquido pericárdico. No se observa adenopatías. Calcificaciones mamarias bilaterales. Área nodular de 32 mm en la mama izquierda, inespecífica, puede corresponder a nódulo o a acúmulo de tejido glandular. No se observa lesiones óseas destructivas. Quiste de aspecto simple exofítico renal derecho de 60 mm. Lesión nodular sólida submandibular izquierda sólida con áreas hipodensas, concordante con diagnóstico de referencia.

Impresión diagnóstica:
Nódulos pulmonares bilaterales, de naturaleza indeterminada. Enfisema pulmonar. Ateromatosis aortocoronaria, con placas de aspecto vulnerable parietales aórticas. Dilatación de cámaras cardíacas izquierdas.